Informe de TC de tórax
Hallazgos: Árbol traqueo-bronquial principal permeable. No se observa focos de condensación. Aumento del tamaño del nódulo sólido subpleural del segmento apical del lóbulo superior derecho, actualmente mide 26 mm (antes 20 mm). Nódulo sólido en el segmento apicoposterior izquierdo de 4 mm sin cambios significativos respecto a estudio previo (imagen 40). No han aparecido nuevos nódulos sospechosos. Atelectasias subsegmentarias en el lóbulo medio y língula. Superficie pleural sin alteraciones. Derrame pericárdico de similar cuantía respecto a estudio previo. Corazón levemente aumentado tamaño. Ateromatosis coronaria. Grandes vasos mediastínicos de calibre conservado. Aorta con placas ateromatosas calcificadas. Adenopatías mediastínicas sin cambios significativos. No han aumentado de tamaño otras adenopatías. En el esqueleto torácico no se observan lesiones destructivas. Cambios degenerativos dorsolumbares. Reservorio de quimioterapia ubicado en pectoral derecho con extremo distal del catéter en vena cava superior. Resto sin cambios.
Impresión: Significativo aumento del tamaño de nódulo del lóbulo superior derecho. Leve cardiomegalia. Resto sin cambios significativos.